TOMOGRAFÍA COMPUTADA DE TÓRAX

HALLAZGOS:
Vía aérea principal permeable. Nodulo de 2 mm en el segmento basal anteromedial del lóbulo inferior izquierdo (imagen 124). No se observa derrame pleural ni neumotórax. Grandes vasos mediastínicos de trayecto y calibre normales. Corazón de tamaño normal. No se observan linfonodos mediastínicos mayores de 10 mm.

IMPRESIÓN:
Pequeño nodulo pulmonar de naturaleza indeterminada.